TC DE TÓRAX

HALLAZGOS:
Situs inversus. Árbol tráqueo-bronquial principal permeable. Grandes vasos mediastínicos calibre normal. Pulmones bien insuflados, sin imágenes de condensación, nódulos ni evidencia de enfermedad intersticial. Quiste aéreo de 8 mm en segmento basal anteromedial del lóbulo inferior izquierdo. Diminuta bula subpleural apical izquierda de 5 mm. No se observa derrame pleural. No se observa linfonodos mediastínicos aumentados de tamaño. Corazón de tamaño normal con dispositivo de oclusión CIV en el aspecto posterior del tabique interventricular. Alambres de esternotomía indemnes.

IMPRESIÓN:
Situs inversus. Examen sin hallazgos sugerentes de enfermedad intersticial pulmonar.